TC DE TÓRAX

HALLAZGOS:
Tráquea y bronquios permeables, de calibre normal. Engrosamiento bronquial bilateral mayor en los lóbulos inferiores. Focos de condensación en los segmentos basal posterior y lateral de ambos lóbulos inferiores, mayor izquierda, asociado a numerosos nódulos centrolobulillares con morfología de árbol en brote distribuidos en estos lóbulos y en menor magnitud LM y língula. Enfisema centrolobulillar mayor en los lóbulos superiores No se observa derrame pleural. Placas de calcio a la pared aórtica y en arterias coronarias. El tronco de la arteria pulmonar mide 31 mm. Corazón aumentado de tamaño. Electrodos marcapasos en VD, VI y aurícula derecha. No se observan linfonodos mediastínicos aumentados de tamaño. Nódulo suprarrenal derecho compatible con adenoma. Atrofia renal derecha. Alambres de esternotomía.

IMPRESIÓN DIAGNÓSTICA:
Hallazgos compatibles con neumonía y bronquiolitis infecciosa de lóbulos inferiores. Cardiomegalia. Leve aumento de calibre del tronco de la arteria pulmonar. Aterosclerosis aórtica y coronaria.